TC de tórax

Hallazgos:
Vía aérea principal permeable. Algunos fenómenos de impactación mucosa de la vía aérea periférica en el lóbulo superior derecho. No se observa focos de condensación ni nódulos pulmonares sospechosos. Nódulo calcificado de 4 mm en el segmento basal posterior del lóbulo inferior derecho, benigno (imagen 138). Opacidades lineales retractiles y en vidrio esmerilado en los segmentos apical y posterior del lóbulo superior derecho. No se identifica derrame pleural. Corazón de tamaño normal. Grandes vasos del mediastino de calibre normal. Dilatación de arterias bronquiales e intercostales que se dirigen hacia la superficie pleural del lóbulo superior derecho No se identifica adenopatías mediastínicas. No se observan lesiones óseas destructivas.

Impresión:
Opacidades lineales, retráctiles de aspecto residual en lóbulo superior derecho. Hipertrofia de arterias bronquiales, y aparentes colaterales trans pleurales hacia lóbulo superior derecho según lo descrito.